Informe de TC de tórax
Descripción de hallazgos: Árbol tráqueo-bronquial principal permeable. Grandes vasos mediastínicos de trayecto y calibre normal. Pulmones bien insuflados, sin sombras de condensación ni nódulos. No se observa derrame pleural. No se observa linfonodos mediastínicos aumentados de tamaño. Corazón de tamaño normal. Moderada dilatación focal en el tercio medio del esófago, en la zona de resección del tumor, donde se observa un clip metálico.
Impresión: Dilatación focal del esófago en la zona de resección del tumor.